Informe de TC de tórax

Descripción de hallazgos:
Árbol tráqueo-bronquial principal permeable. No se observan focos de condensación. Nódulo pulmonar en el segmento lateral del lóbulo inferior izquierdo, mide 4 mm, sin variaciones significativas (IMG 115). No se observa derrame pleural. Pericardio sin alteraciones. Corazón de tamaño normal. Grandes vasos mediastínicos de calibre y trayecto normales. Reservorio de quimioterapia en región pectoral derecha con catéter venoso central en aurícula derecha. No se observan linfonodos mediastínicos aumentados de tamaño, el linfonodo paratraqueal inferior derecho descrito en estudio previo mide actualmente 7 mm, sin cambios. Esqueleto torácico sin lesiones traumáticas ni infiltrativas evidentes.

Impresión:
Nódulo pulmonar izquierdo de naturaleza indeterminada, sin cambios.